HALLAZGOS:
Vía aérea principal permeable. Tubo traqueal a 15 mm de la carina. Sonda enteral con extremo distal en antro gástrico. Atelectasias subsegmentarias de las regiones posteriores de ambos lóbulos inferiores. Leve derrame pleural bilateral, sin signos de loculación. Corazón de tamaño normal. Grandes vasos mediastínicos de calibre y trayecto normales. Placas de ateroma calcificadas en el arco aórtico. Adenopatía subcarinal de 10 mm de diámetro sin cambios respecto a estudio previo. No se observa lesiones óseas traumáticas ni destructivas.

IMPRESIÓN:
Leve derrame pleural bilateral, sin signos de loculación. Atelectasias bibasales.